Hallazgos:
Árbol traqueo-bronquial principal permeable. Pulmones adecuadamente insuflados, sin imágenes de condensación. Nódulo pulmonar de 4 mm en el segmento posterior del lóbulo superior derecho (imagen 94) y de 3,5 mm en la periferia del segmento superior del lóbulo inferior ipsilateral. Imagen quística pulmonar de 14 mm en el segmento anterior del lóbulo superior izquierdo (imagen 122). No se observa derrame pleural. Corazón de tamaño normal, pericardio sin alteraciones. Ateromatosis de arterias coronarias. Grandes vasos mediastínicos de trayecto y calibre normales. Gruesas calcificaciones en el plano valvular aórtico. Ateromatosis cálcica de la aorta descendente. Ateromatosis cálcica de vasos supraaórticos. No se observan linfonodos mediastínicos aumentados de tamaño. Esqueleto torácico sin lesiones traumáticas ni infiltrativas evidentes.

Impresión diagnóstica:
Estudio sin evidencia de enfermedad pulmonar intersticial. Nódulos pulmonares derechos de naturaleza indeterminada. Ateromatosis aórtica- coronoria y de vasos supraaórticos. Calcificación valvular aórtica.